Hallazgos: Árbol traqueo-bronquial principal permeables. No se observan imágenes de condensación ni nódulos sospechosos. Finas bandas atelectásica basales. Corazón aumentado de tamaño. Signos de hipertrofia ventricular izquierda, con realce parietal y restos de medio de contraste de la pared septal en sus tercios medio y la región apical, Extensas calcificaciones en vasos coronarios. gruesas calcificaciones en el anillo la válvula mitral Pericardio de grosor normal, sin alteraciones del tejido adiposo epipericárdico. No se identifica derrame pericárdico ni derrame pleural. Aorta de calibre y trayecto normales. Placas calcificadas en arco y porción descendente de la aorta y en vasos supra aórticos. Leve dilatación del tronco la arteria pulmonar, que mide 33 mm de diámetro. No se observan linfonodos mediastínicos mayores de 10 mm. Resto del estudio sin cambios significativos.
Impresión: Hallazgos compatibles con de infarto agudo al miocardio anteroseptal y ápex. Examen sin hallazgos sugerentes de pericarditis. Dilatación del tronco arterial pulmonar. Ateromatosis aortocoronaria y de vasos supraaórticos.